TC de tórax

Hallazgos:
Árbol tráqueo-bronquial principal permeable. Grandes vasos mediastínicos de trayecto y calibre normal. Tronco de arteria pulmonar mide 27 mm. Corazón de tamaño normal. Pulmones bien insuflados, sin imágenes de condensación ni nódulos. No se observa derrame pleural. No se observa linfonodos mediastínicos aumentados de tamaño. Tiroides aumentada de tamaño e hipodensa, puede corresponder a tiroiditis, caracterizar con ultrasonido.

Impresión:
TC de torax sin hallazgos patológicos. Bocio.